TC DE TÓRAX

HALLAZGOS:
Examen técnicamente adecuado, con buena opacificación de la arteria pulmonar y sus ramas. Se observan defectos de llene arteriales centrales segmentarios para los segmentos posterior del LSD y segmento basal anterior del LID y subsegmentarios para el segmento anterior del LSD y basal posterior del LID compatibles con trombos. Dudoso defecto de llene subsegmentaria lingular inferior. Tronco de la arteria pulmonar de 25 mm de diámetro. Cámaras cardiacas de tamaño conservado, con relación VD/VI < 1. Grandes vasos mediastínicos sin alteraciones. No se observan linfonodos mediastínicos aumentados de tamaño. Superficies pleurales y pericardio sin alteraciones. Árbol traqueo-bronquial principal permeable. Tubo traqueal a 28 mm la carina. Múltiples focos de vidrio esmerilado difusos en todos los lóbulos asociados a engrosamiento septal, lo que da un patrón en empedrado, algunos de estos se asocian a focos de condensación, mayor hacia las bases y a izquierda. Esqueleto torácico sin lesiones aspecto agresivo. Nódulo tiroideo derecho heterogéneo predominantemente hipodenso de 32 x 24 mm. Vías venosas centrales bilaterales, con extremos distales en vena cava superior. Sonda enteral con extremo distal infradiafragmático.

IMPRESIÓN:
Tromboembolismo pulmonar segmentario y subsegmentario en la regiones descritas, sin signos de sobrecarga ventricular derecha. Hallazgos altamente sugerentes para neumonía COVID 19. Nódulo tiroideo derecho.